Hallazgos: Árbol tráqueo-bronquial principal permeable. Grandes vasos mediastínicos de trayecto y calibre normal. Pulmones bien insuflados, sin imágenes de condensación. Se observan múltiples nódulos, en segmento anterior del lóbulo superior derecho nódulo sólido 4 mm, segmento lateral de lóbulo medio derecho nódulo de 5 mm, segmento superior de lóbulo inferior derecho uno de 3 mm y segmento basal posterior del lóbulo inferior derecho 3 nódulos de 4, 3, 2 mm. En segmento ápico-posterior de lóbulo superior izquierdo 2 nódulos de 2 mm y en segmento superior de língula un nódulo sólido de 5 mm. No se observa derrame pleural. No se observa linfonodos mediastínicos aumentados de tamaño. Corazón de tamaño normal.
Impresión: Múlpliples pequeños nódulos pulmonares de naturaleza indeterminada.